Hallazgos: Pulmones hipoinsuflados lo que limita técnicamente el examen. Árbol tráqueo-bronquial principal permeable. No se observa imágenes de condensación ni nódulos mayores de 5 mm en los segmentos evaluables. No se observa derrame pleural. No se observa linfonodos mediastínicos aumentados de tamaño. Linfonodos paracardiacos derechos prominentes. Corazón de tamaño normal. Grandes vasos mediastínicos de trayecto y calibre normales. Pequeñas calcificaciones del ligamento amarillo en vértebras dorsales superiores. Imagen focal esclerótica del segundo arco lateral costal izquierdo que mide 5 mm.
Impresión diagnóstica: Imagen focal esclerótica del segundo arco lateral costal izquierdo de naturaleza indeterminada.